Informe de TC de tórax
Hallazgos: Árbol traqueobronquial principal permeable. Pulmones sin imágenes de condensación. Fina atelectasia subsegmentaria lingular inferior. Tres nódulos pulmonares sólidos de 5 y 3 mm en los segmentos anterior y posterior del lóbulo superior derecho, respectivamente (imágenes 141, 142 y 135). Tenues opacidades en vidrio esmerilado bibasales, asociadas a mínimo engrosamiento septal, que persisten en adquisición en prono. No se observa panal ni bronquiolectasias por tracción. Superficies pleurales y pericardio sin alteraciones. Aurícula izquierda discretamente aumentada de tamaño. Grandes vasos mediastínicos de trayecto y calibre normales. Linfonodo retrocrural derecho de 10 mm. Lesión hipodensa con características de agresividad, en el cuerpo y elementos posteriores de T1, conocida. El resto de la columna dorsal muestra signos de osteocondrosis y espondilosis.
Impresión: Adenopatía retrocrural derecha. Pequeños nódulos pulmonares del lóbulo superior derecho, de naturaleza indeterminada. Lesión focal con características de agresividad en T1, conocida. Tenue vidrio esmerilado pulmonar bibasal, inespecífico.